INFORME DE TC DE TÓRAX
DESCRIPCIÓN DE HALLAZGOS: Árbol traqueobronquial principal permeable. Pulmones sin imágenes de condensación ni nódulos. Finas bandas atelectásicas basales posteriores. Superficies pleurales y pericardio sin alteraciones. Corazón de tamaño normal. Ateromatosis coronaria. Grandes vasos mediastínicos de trayecto y calibre normales. No se observa linfonodos mediastínicos aumentados de tamaño. Esqueleto torácico sin lesiones. Nódulos tiroideos hipodensos bilaterales, el mayor a derecha de 7 mm de diámetro, sin cambios. Reservorio de quimioterapia subcutáneo pectoral derecho, con extremo distal en vena cava superior.
IMPRESIÓN: Sin evidencias de diseminación de primario conocido. Nódulos tiroideos. Ateromatosis coronaria.